Tomografía computada de tórax

Hallazgos:
Vía aérea principal permeable. Engrosamiento bronquial difuso. Bronquiectasias cilíndricas de lóbulos inferiores y lóbulo medio. Patrón de atenuación en mosaico pulmonar bilateral, con áreas de vidrio esmerilado peribroncovascular, que han disminuido significativamente y algunos lobulillos de atrapamiento aéreo. No se identifica nódulos sospechosos. Superficie pleural y pericardio sin alteraciones. Grandes vasos mediastínicos sin alteraciones. Calcificaciones en el origen del tronco braquiocefálico derecho. Corazón de tamaño normal. No se observa linfonodos mediastínicos aumentado de tamaño. No se observa lesiones de aspecto agresivo en el esqueleto torácico. Esteatosis hepática difusa.

Impresión diagnóstica:
Bronquiectasias y signos de enfermedad de la vía aérea pequeña. Disminución significativa del vidrio esmerilado descrito previamente.